Informe de TC de tórax

Hallazgos:
Aorta torácica de calibre y trayecto conservados en todos sus segmentos. No se observan puntos de extravasación del medio de contrastes, hematomas ni flaps de disección. Tronco de la arteria pulmonar de 24 mm de diámetro. Corazón de tamaño normal. Linfonodos mediastínicos de tamaño normal. Árbol traqueo-bronquial principal permeable. Pulmones adecuadamente insuflados, sin imágenes de condensación. Fenómenos hipoventilatorios en ambas bases. Superficies pleurales y pericardio sin alteraciones No se observa derrame pleural ni neumotórax. Esqueleto torácico sin lesiones.

Impresión:
Examen sin hallazgos significativos.